TC de tórax

Descripción de hallazgos:
No se observa un foco de contusión pulmonar. Opacidades lineales de aspecto hipo ventilatorio posteriores. Grandes vasos de configuración y calibre conservado. Corazón de tamaño normal. Linfonodos mediastínicos sin alteración. No se observan lesiones óseas.

Impresión:
Examen sin hallazgos significativos.